Descripción de hallazgos: Permeabilidad del árbol traqueo bronquial hasta los bronquios principales. Obliteración de los bronquios segmentarios basales derecho. Extensa condensación pulmonar en el lóbulo inferior derecho, levemente heterogénea con uso de contraste endovenoso y asociado a derrame pleural. Con el uso de contraste endovenoso no se observan masas definidas ni focos evidentes de necrosis. La vascularización pulmonar de morfología y calibre conservado. El derrame en relación a la condensación se observa tabicado con engrosamiento pleural y áreas de mayor densidad en su espesor que pudiera corresponder a contenido hemático. En el lóbulo medio y lóbulo superior se ha agregado extenso engrosamiento de septos internos lobulillares y de paredes bronquiales, de contorno liso y bien definido. También se visualizan imágenes nodulares, particularmente en el lóbulo medio de hasta 15 mm, algunas de ellas con vidrio esmerilado adyacente. En el pulmón izquierdo se observan opacidades de relleno alveolar peribronquiales en el segmento anteromedial. No se observa derrame pleural a este lado. Corazón aumentado de tamaño, por crecimiento ventricular izquierdo. Prótesis valvular metálica aórtica. Grandes vasos mediastínicos de trayecto normales. El tronco de la arteria pulmonar mide 24 mm. Dilatación de la vena ácigos. Ateromatosis aórtica. No se observan adenopatías hiliares o mediastínicas. Linfonodos cervicales inferiores y axilares normales. Dilatación de sistema de la vena ácigos y circulación colateral en el abdomen. Filtro de vena cava inferior. Esqueleto óseo sin lesiones de aspecto infiltrativo. Alambres de esternotomía continuos. Colelitiasis. Esplenomegalia.
Impresión: Extensa condensación persistente en el lóbulo inferior derecho que plantea el diagnóstico diferencial entre un compromiso infeccioso y una enfermedad neoplásica. Derrame pleural derecho. Extenso engrosamiento intersticial derecho. Cardiomegalia. Prótesis valvular aórtica.